HALLAZGOS: Examen técnicamente adecuado, con buena opacificación de la arteria pulmonar y sus ramas. No se observan defectos de llene en el árbol arterial pulmonar compatibles con trombos. Tronco de la arteria pulmonar de 28 mm de diámetro. Cámaras cardiacas de tamaño conservado, con relación VD/VI < 1. Pericardio sin alteraciones. Grandes vasos mediastínicos sin alteraciones. No se observan linfonodos mediastínicos aumentados de tamaño. No se observan focos de condensación ni nódulos sospechosos Derrame pleural bilateral leve, mayor a izquierda. Atelectasia parcial del lóbulo inferior izquierdo y bandas atelectásicas en el lóbulo superior y lóbulo inferior derechos. Leve neumotórax bilateral. Árbol traqueo-bronquial principal permeable. Esqueleto torácico sin lesiones traumáticas ni infiltrativas evidentes. Reservorio de quimioterapia en región pectoral derecha con extremo distal del catéter desplazado ubicado en mediastino anterior.
IMPRESIÓN: Examen sin evidencias de tromboembolismo pulmonar. Atelectasia parcial del lóbulo inferior izquierdo y bandas atelectásicas en pulmón derecho. Leve derrame pleural bilateral mayor a izquierda. Leve neumotórax bilateral. Reservorio de quimioterapia con extremo distal de su catéter desplazado en mediastino anterior.